TC de tórax
Descripción de hallazgos: Examen técnicamente limitado por hipoinsuflación pulmonar e importante artefacto de movimiento. Árbol traqueo-bronquial principal permeable, con escasas secreciones en la tráquea. Tubo traqueal con su extremo distal a 30 mm de la carina. Han regresado parcialmente los focos de condensación en los segmentos posterior del LSD y superior y basal posterior del LID. Las opacidades de relleno alveolar y atelectasia de los lóbulos inferiores y língula también han regresado parcialmente. Ha progresado el derrame pleural bilateral, de moderada cuantía a derecha y leve a izquierda, sin signos de organización. Se han retirado los tubos pleurales y mediastínico, constatando regresión del neumomediastino. Neumotórax laminar derecho. Persiste el derrame pericárdico, de moderada cuantía, con densidad de agua. Cambios post cirugía de revascularización miocárdica. Corazón aumentado de tamaño, con adelgazamiento de la pared lateral apical del VI, sin variaciones significativas. Prótesis valvular mitral. Clips quirúrgicos en el mediastino adyacentes a la aorta ascendente. Los grandes vasos mediastínicos mantienen calibre normal. Pequeña imagen nodular densa adyacente al aspecto anterior de la pared de la aorta ascendente de 15 mm, sugerente de colección hemática. No han aparecido adenopatías mediastínicas ni hiliares. Dos catéteres yugulares derechos con extremo distal en vena cava superior y aurícula derecha, sin cambios de posición. Se ha instalado una sonda enteral con el extremo avanzado hacia la tercera porción duodenal. No han aparecido lesiones óseas destructivas ni infiltrativas. Ha regresado casi completamente en enfisema de partes blandas de pared torácica anterior. Alambres de esternotomía continuos y bien alineados. Electrodos epicárdicos. No se observa lesiones óseas infiltrativas. Leve a moderada ascitis. Colelitiasis.
Impresión diagnóstica: Control de neumonía multifocal con regresión parcial de los infiltrados alveolares bilaterales. Progresión del derrame pleural bilateral. Regresión del neumomediastino anterior y del neumotórax bilateral. Aparición de pequeña imagen densa adyacente aspecto anterior de la pared de la aorta ascendente, sugerente de pequeña colección hemática residual. Derrame pericárdico moderado. Resto del estudio sin cambios significativos.